Informe de TC de tórax

Hallazgos:
Artefactos por movimiento que limita la evaluación. Árbol traqueobronquial principal permeable. En estas condiciones no se identifican bronquiectasias. Parénquima pulmonar sin imágenes de condensación ni nódulos sospechosos. Algunos nódulos bilaterales clasificados menores a 4 mm, benignos. No se observa derrame pleural. Pericardio sin alteraciones. Corazón aumentado de tamaño a expensas de cavidades izquierdas con significativa dilatación de la aurícula izquierda. Grandes vasos mediastínicos de trayecto y calibre normales. Placas ateromatosas parcialmente calcificadas en aorta y de vasos supraaórticos. Tronco de la arteria pulmonar mide 27 mm. No se observa linfonodos mediastínicos aumentados de tamaño. Fracturas antiguas con signos de consolidación entre los 9 al 12° arcos costales posteriores izquierdos.

Impresión:
Cardiomegalia, con significativo dilatación auricular izquierda. Ateromatosis aórtica y de vasos supraaórticos. Fracturas costales izquierdas antiguas.